Tomografía computada de tórax

Hallazgos:
Árbol traqueo-bronquial principal permeable. Pulmones sin imágenes de condensación ni nódulos sospechosos. Densidades lineales basales posteriores izquierdas de aspecto atelectásicas. No se observa derrame pleural ni pericárdico. Silueta cardíaca de tamaño normal. Grandes vasos mediastínicos de calibre y tamaño normales. No se observan linfonodos mediastínicos aumentados de tamaño. Esqueleto torácico sin lesiones traumáticas ni infiltrativas.

Impresión diagnóstica:
Examen sin evidencia de diseminación torácica de enfermedad de base.